INFORME DE TC DE TÓRAX

DESCRIPCIÓN DE HALLAZGOS:
Vía aérea principal permeable. No se observa focos de condensación de nódulos pulmonares sospechosos. Fenómenos atelectásico bibasales. Pequeños nódulos calcificados pulmonares bilaterales menores de 3 mm, benignos. Mínimo derrame pleural izquierdo. Grandes vasos mediastínicos permeables y de calibre conservado, con placas de ateroma parietales aórticas y de troncos supraaórticos, destacando una placa hipodensa en el origen de la arteria subclavia izquierda, con estenosis menor del 50%. Corazón de tamaño normal. Calcificaciones en planos valvulares aórtico y mitral. Leve derrame pericárdico. Linfonodos mediastínicos de tamaño normal. Engrosamiento parietal concéntrico de los tercios medio y distal del esófago torácico, con un imagen hipodensa aparentemente en relación a la submucosa, sin alteraciones del tejido circundante. Nódulos hipodensos tiroideos bilaterales, el mayor de 14 mm a izquierda. Esqueleto torácico sin lesiones destructivas.

IMPRESIÓN DIAGNÓSTICA:
Mínimo derrame pleural izquierdo y de leve derrame pericárdico. Ateromatosis aórtica y de troncos supraaórticos. Engrosamiento parietal de esófago medio y distal, que pudiera ser de origen inflamatorio.